Hallazgos:
Vía aérea principal permeable. Han disminuido las atelectasias de los lóbulos inferiores. No ha aparecido neumotórax, derrame pleural ni condensaciones. Corazón y vasos del mediastino sin cambios. No se observa adenopatías ni lesiones óseas. Lesión de estirpe lipomatosa en la pared torácica derecha, sin cambios.